TC de tórax

Descripción de hallazgos:
Tráquea y bronquios principales permeables. En el parénquima pulmonar se observa enfisema paraseptal de predominio en las regiones superiores con bulas de hasta 2,1 cm de diámetro. En el segmento ántero-medial del lóbulo inferior izquierdo se observa un nódulo de 5 mm y en el segmento lateral un nódulo de 7 mm, no calcificado. Otro nódulo se observa en situación subpleural en el lóbulo superior izquierdo no mayor de 2 mm. Banda lineal atelectásica o residual en el lóbulo medio. No se observan otros nódulos. No hay focos de condensación. Superficies pleurales normales. En el mediastino los grandes vasos presentan configuración y calibre conservado. Corazón de tamaño normal. No se observan linfonodos hiliares o mediastínicos aumentados de tamaño.

Impresión:
Enfisema pulmonar. Pequeños nódulos pulmonares izquierdos de aspecto tomográfico indeterminado.